TC de tórax

Hallazgos:
Examen limitado por artefacto de movimiento respiratorio, lo que limita la evaluación de las ramas subsegmentarias. Se obtiene adecuada opacificación de la arteria pulmonar y sus ramas. En la rama que irriga el segmento basal anterior del lóbulo inferior derecho presenta una imagen endoluminal compatible con trombo; no se observan otras imágenes endoluminales sugerentes de trombosis. Tronco de la arteria pulmonar de calibre normal (2.7 cm). Arbol traqueo bronquial principal permeable. Se observa derrame pleural bilateral, moderado a izquierda y leve a derecha. Aorta con múltiples calcificaciones parietales. Leve cardiomegalia, relación ventrículo derecho - ventrículo izquierdo menor a 1. Ateromatosis coronaria. No se observa derrame pericárdico.

Impresión:
Examen positivo para TEP a nivel del segmento basal anterior del lóbulo inferior derecho, sin signos de sobrecarga del ventrículo derecho. Derrame pleural bilateral, moderado a izquierda y leve a derecha.